TOMOGRAFÍA COMPUTADA DE TÓRAX
HALLAZGOS: Tráquea y bronquios principales permeables. Leve engrosamiento difuso de las paredes bronquiales. No se observa ni áreas de condensación ni nódulos de carácter sospechoso. No se identifica signos de enfermedad pulmonar intersticial. No se observa derrame pleural. Corazón de tamaño normal. Calcificaciones coronarias. Arteria pulmonar de calibre conservado. Aorta de calibre normal, con escasas calcificaciones parietales. No se identifica adenopatías. Glándula tiroides aumentada de tamaño. Pequeña hernia hiatal por deslizamiento. Mielolipoma suprarrenal izquierdo de 6.2 cm. Lesiones focales hipodensas hepáticas en el segmento IV, la mayor de 20 mm, pueden corresponder a quistes. No se identifica lesiones óseas destructivas. Hemangioma en cuerpo vertebral de T9.
IMPRESIÓN: Bocio. Pequeña hernia hiatal. Mielolipoma suprarrenal izquierdo.